HALLAZGOS: Árbol traqueo-bronquial principal permeable. Significativa disminución de tamaño de masa mediastínica anterior que en examen anterior media 150 x 85 mm, en el eje axial y actualmente mide 92 x 57 mm. en este mismo eje, provocando menor desplazamiento de las estructuras broncovasculares del segmento anterior del LSD y LM. Menor compresión de vena cava superior y del tronco venoso braquiocefalico izquierdo. Atelectasias subsegmentarias en LID Superficies pleurales sin alteraciones. Corazón de tamaño normal. Ya no se observa derrame pericardico. Resto de vasos mediastínicos de trayecto y calibre normales. El tronco de la arteria pulmonar mide 25. Los linfonodos mediastínicos han disminuído de tamaño, y actualmente ninguno sobrepasa los 10mm en su eje menor. También han disminuido de tamaño las adenopatias supraclaviculares. Esqueleto torácico sin lesiones.
IMPRESIÓN DIAGNÓSTICA: Significativa disminución de tamaño de la masa mediastínica anterior y disminución de tamaño de adenopatías mediastínicas y supraclaviculares.